TC DE TÓRAX

HALLAZGOS:
Tráquea y bronquios principales permeables. No se identifican focos de condensación. Imagen nodular poligonal y subpleural en segmento posterior del LID de 3mm (209) con aspecto de linfonodo intrapulmonar, sin cambios. No se observan nódulos pulmonares sospechosos. No se observa derrame pleural. Grandes vasos mediastínicos permeables. Algunas placas ateromatosas parietales no calcificadas en el arco aórtico y aorta descendente. Corazón de tamaño normal. No se observa derrame pericardico. Nódulos tiroideos bilaterales, sin cambios. Compromiso osteoblástico difuso de similares características que en estudio previo. No se observa fracturas. Reservorio de quimioterapia en la región pectoral izquierda, con catéter con extremo distal en VCS. Prótesis mamarias.

IMPRESIÓN:
Examen sin evidencia de diseminación torácica.